TC de tórax
Hallazgos: Examen técnicamente adecuado, con buena opacificación de la arteria pulmonar y sus ramas. Se identifican defectos de llene endovasculares compatibles con trombos en la rama arterial segmentaria y supra segmentarias derechas con compromiso del segmento posterior del lóbulo superior derecho. También pequeño defecto de llene en rama subsegmetaria para el segmento basal lateral del lóbulo inferior derecho. Tronco de la arteria pulmonar de 31 mm de diámetro. Relación VD/VI < 1, valor en rango normal. Grandes vasos mediastínicos sin alteraciones, con algunas pequeñas placas calcicas parietales en arco aórtico y vasos supra aórticos. Linfonodos mediastínicos de tamaño normal. Corazón aumentado de tamaño a expensas del ventrículo izquierdo. Superficies pleurales y pericardio sin alteraciones. Árbol traqueo-bronquial principal permeable. Pulmones adecuadamente insuflados, sin imágenes de condensación ni nódulos. Esqueleto torácico sin lesiones.
Impresión: Tromboembolismo pulmonar derecho con compromiso de la rama segmentaria, suprasegmentarias para el segmento posterior del lóbulo superior derecho, y para el segmento basal lateral del lóbulo inferior derecho. Aumento de diámetro del tronco de la arteria pulmonar.